Informe de TC de tórax

Hallazgos:
Tráquea y bronquios principales permeables y de calibre normal. En el segmento posterior del lóbulo inferior derecho se visualiza un nódulo de 5 mm no calcificado y adyacente a éste una opacidad nodular de 6 mm. En el segmento posterior del lóbulo inferior izquierdo se observa un nódulo de 4 mm, que se visualizaba en tomografías previas de abdomen en año 2008 y no presenta variaciones. No se observan otros nódulos definidos, solo algunas opacidades pseudo nodulares. Superficies pleurales normales. Grandes vasos de configuración y calibre normal. Corazón de tamaño conservado. Linfonodos hiliares y mediastínicos sin alteración. No se observan lesiones óseas.

Impresión:
Nódulo pulmonar izquierdo, sin cambios al comparar con estudios previos. Nódulo pulmonar derecho de naturaleza indeterminada.